Tomografía computada de tórax
Hallazgos: Tráquea permeable. Nódulos y masas pulmonares bilaterales de distribución al azar sin cambios significativos. La masa de mayor tamaño mide 43 mm y se encuentra en relación a los segmentos basales del lóbulo inferior derecho (imagen 106). Ocupación bronquiolar a nivel de lóbulo inferior derecho, sin cambios. Superficies pleurales y pericardio sin alteraciones. Corazón de tamaño normal. Grandes vasos mediastínicos de trayecto y calibre normales. Múltiples adenopatías hiliares y mediastínicas confluentes, con realce periférico y centro necrótico, la mayor paratraqueal derecha de 54 mm, sin cambios significativos. Adenopatías cervicales inferiores bilaterales que han aumentado de tamaño p.ej. una de ellas izquierda medía 11 mm actualmente mide 18 mm. Esqueleto torácico sin lesiones traumáticas ni infiltrativas evidentes.
Impresión: Control de neoplasia renal. Nódulos pulmonares y adenopatías hiliares y mediastínicas de aspecto secundario, sin cambios significativos. Aumento de tamaño adenopatías cervicales inferiores.